TC de tórax

Hallazgos:
Signos de lobectomía superior izquierda. Vía aérea principal permeable, con discreto engrosamiento parietal difuso. No se observa focos de condensación. Pequeño nódulo pulmonar sólido de 5 mm en el segmento superior del lóbulo inferior derecho (imagen 174). Leve enfisema pulmonar paraseptal. No se observa derrame pleural. Grandes vasos mediastínicos permeables y de calibre conservado. Corazón de tamaño normal. Mínima cantidad líquido pericárdico. Calcificaciones coronarias. Adenopatía paracardíaca derecha de 8 mm. No se observa lesiones óseas infiltrativas

Impresión:
Pequeño nódulo pulmonar del lóbulo inferior derecho, de naturaleza indeterminada. Adenopatía paracardíaca derecha. Leve enfisema pulmonar. Ateromatosis coronaria.